Hallazgos: Árbol tráqueo-bronquial principal permeable, con leve engrosamiento de las paredes bronquiales. Impactación mucosa en tráquea y bronquios segmentarios del LID. Campos pulmonares sin imágenes de condensación. Nódulo sólido central de 12 mm en la región basal del lóbulo inferior izquierdo, estable en tamaño. No es visible el pequeño nódulo del lóbulo superior izquierdo en este estudio. No han aparecido nuevos nódulos. Grandes vasos mediastínicos de trayecto y calibre normal. Ateromatosis aórtica. No se observa linfonodos mediastínicos aumentados de tamaño. No se observa derrame pleural ni pericárdico. Corazón de tamaño normal. Esqueleto torácico sin lesiones destructivas. Reservorio de quimioterapia torácico derecho con catéter con extremo en vena cava superior.
Impresión: Nódulo sólido del LII estable en tamaño. Ateromatosis aórtica.